Tomografía computada de tórax

Hallazgos:
Arbol traqueo bronquial principal permeable. Pulmones adecuadamente insuflados. Atelectasia subsegmentarias en lóbulo medio y língula. No se observan focos de condensación ni nódulos sospechosos. Superficies pleurales y pericardio sin alteraciones. Grandes vasos mediastínicos de calibre y trayecto conservado. Corazón de tamaño conservado. Linfonodos mediastínicos de tamaño normal. Esqueleto torácico sin lesiones de aspecto agresivo.

Impresión:
Examen sin hallazgos de significado patológico.